Descripción de hallazgos:
Vía aérea principal permeable. Pulmones bien insuflados. No se observa focos de condensación. Nódulo pulmonar sólido de 3 mm en el segmento posterior del lóbulo superior derecho (imagen 85), otro nódulo pulmonar de 2 mm en el segmento apicoposterior del lóbulo superior izquierdo (imagen 99), sin cambios. No han aparecido nuevos nódulos. Superficies pleurales y pericardio sin alteraciones. Corazón de tamaño normal. Grandes vasos mediastínicos de calibre y trayecto conservado. Placas de ateroma parcialmente calcificadas en aorta. No se observa linfonodos mediastínicos aumentados de tamaño. Esqueleto torácico sin lesiones traumáticas ni infiltrativas. Pequeña hernia hiatal por deslizamiento. Cambios postquirúrgicos en mama derecha con clips metálicos adyacentes al pectoral mayor. Nódulos calcificados en ambas mamas.

Impresión:
Control de nódulos pulmonares, sin cambios. Hernia hiatal. Ateromatosis aórtica.